TC de tórax
Descripción de hallazgos: Árbol traqueo-bronquial principal permeable. Pulmones sin imágenes de condensación. Pequeños nódulos de 3 mm en el segmento anterior del lóbulo superior derecho (imagen 91), segmento lateral del lóbulo medio (imagen 164) y segmento apicoposterior del lóbulo superior izquierdo (imagen 85), sin cambios con respecto al estudio previo. No han aparecido nuevos nódulos. Opacidad subpleural en el segmento basal posterior del lóbulo inferior izquierdo (imagen 260), de aspecto atelectásico, sin variaciones significativas. Superficies pleurales y pericardio sin alteraciones. Corazón de tamaño normal. Grandes vasos mediastínicos de trayecto y calibre normales. No se observa linfonodos mediastínicos aumentados de tamaño. Cambios post quirúrgicos del cuerpo vertebral T11. No han aparecido nuevas lesiones óseas destructivas ni traumáticas. Reservorio de quimioterapia pectoral derecho con extremo distal en vena cava superior.
Impresión: Pequeños nódulos pulmonares bilaterales de naturaleza indeterminada, sin cambios.